Hallazgos: La lesión del LSD ha disminuido de tamaño, tanto la región cavitada como el componente de partes blandas. Ambas en conjunto medían 3.2 cm y actualmente mide 2.2 cm en el mismo plano. No se observan otros nódulos ni focos de condensación. Grandes vasos mediastínicos y corazón sin cambios. Reservorio de quimioterapia en región pectoral izquierda, con catéter subclavio izquierdo con extremo distal la región distal del tronco braquiocefálico izquierdo. Colección líquida del plano muscular de la región dorsal izquierda de menor tamaño que examen previo, media 4.9 x 3.1 cm en el eje axial y actualmente mide 3.4 x 2.2 cm Linfonodos mediastínicos de tamaño normal. Linfonodos supraclavicular izquierdo aumentado de tamaño, estable. Alteraciones de la estructura ósea cervico dorsal sin cambios.
Impresión: Lesión cavitada de aspecto neoplásico en lóbulo superior derecho, de menor tamaño que en estudio anterior. Disminución de volumen de colección líquida dorsal izquierda. Enfisema pulmonar.